TC de tórax

Descripción de hallazgos:
Árbol traqueobronquial principal permeable. Atelectasia pasiva compresiva parcial de lóbulos inferiores y lóbulo medio, relacionada a elevación de ambos hemidiafragmas secundaria a importante ascitis sub diafragmática. No observo derrame pleural ni neumotórax. En parénquima pulmonar no se reconoce áreas de consolidación. Pericardio fino y sin derrame. Corazón y vasos del mediastino de calibre y trayecto normales, no se reconoce linfoadenopatías hiliares ni mediastínicas. El esqueleto torácico no muestra lesiones destructivas.

Impresión:
Atelectasia parcial bibasal.